HALLAZGOS:
Los nódulos pulmonares visualizados en estudios previos no presentan cambios de morfología ni tamaño. No han aparecido otros nódulos. No se observan focos de condensación. Superficies pleurales normales. Corazón de tamaño normal. Dilatación de aorta ascendente con un diámetro máximo de 4,7 cm. No se observa linfonodos hiliares y mediastínicos aumentados de tamaño. Ateromatosis aórtica y de arterias coronarias.

IMPRESIÓN:
Control de nódulos pulmonares sin cambios al comparar con estudios previos.